INFORME DE TC DE TÓRAX
HALLAZGOS: Aorta torácica permeable. Prótesis endovascular en el arco aórtico y aorta descendente proximal. No se observan signos de endofuga. Aorta ascendente y raíz aórtica de calibre normal, la aorta descendente supradiafragmática algo dilatada, mide 34 x 34 mm de diámetro. Placas de ateroma cálcicas y no cálcicas en la aorta descendente, algunas de superficie irregular. No se observa flap de disección ni hematoma parietal aórtico. By-pass carótido subclavio izquierdo, permeable. Trombosis crónica proximal de arteria subclavia izquierda. Tronco arterial braquiocefálico derecho y AC común izquierda permeables. Cámaras cardíacas de tamaño conservado. Calcificaciones en arterias coronarias, el origen de arterias coronarias es normal. No se observa linfonodos mediastínicos aumentados de tamaño. Sin derrame pleural ni pericárdico. Árbol traqueobronquial principal permeable. No se observa focos de condensación. Nódulos pulmonares bilaterales de hasta 6 mm en el segmento apical de lóbulo superior derecho, todos ellos sin cambios en tamaño desde 2015. Enfisema centroacinar bilateral moderado de predominio superior, mayor derecha y paraseptal substancial. Sin lesiones óseas de aspecto agresivo. Disminución difusa de densidad hepática compatible con esteatosis.
IMPRESIÓN: Prótesis endovascular del cayado aórtico y aorta descendente. Ateromatosis aórtica y coronaria, con pequeñas placas de aspecto ulcerado en aorta descendente. Leve dilatación de aorta descendente supradiafragmática. Enfisema pulmonar.